Informe de TC de tórax
Descripción de hallazgos: Tráquea y bronquios principales permeables. Trazas de enfisema centrolobulillar. Estructuras vasculares mediastínicas de trayecto y calibre normales. No se observa linfonodos mediastínicos aumentados de tamaño. Corazón de tamaño normal. Pericardio fino. Grandes vasos mediastínicos de trayecto y calibre normales. Aorta descendente discretamente elongada. No se observan nódulos pulmonares. Catéter de quimioterapia con su extremo distal en vena cava superior.
Impresión diagnóstica: Trazas de enfisema centrolobulillar. Sin signos de diseminación intratorácica de su enfermedad de base.